INFORME DE TC DE TÓRAX
HALLAZGOS: Árbol traqueo-bronquial principal permeable. Condensación y atelectasia basal posterior derecha y, en menor medida, del segmento basal anterior del mismo lóbulo. Foco de vidrio esmerilado en el segmento basal lateral del lóbulo inferior derecho. No se observa nódulos pulmonares sospechosos. Superficies pleurales y pericárdica sin alteraciones. No se observa derrame pleural. Corazón de tamaño normal. Grandes vasos mediastínicos de calibre y trayecto normales. No se observa linfonodos mediastínicos aumentados de tamaño. Esqueleto torácico sin lesiones destructivas ni infiltrativas. Pequeña hernia hiatal por deslizamiento.
IMPRESIÓN: Condensación y atelectasia del lóbulo inferior derecho.